Hallazgos: Árbol traqueo-bronquial principal permeable. Secreción bronquial derecha. Traqueocele posterolateral derecho. Masa sólida, de bordes espiculados, que contacta la pleura y presenta realce heterogéneo, en el segmento basal posterior del LID, que mide 56 x 38 mm en el eje axial, de mayor tamaño. Esta masa no impresiona invadir la pared toracica adyacente. Nódulo espiculado, espontáneamente denso, de 10 x 12 mm, que retrae el parénquima adyacente, en el segmento apical del LSD, sin cambios significativos. Nódulos en segmentos basales del LID de hasta 7 mm. Atelectasia casi completa del lóbulo medio, no presente en estudio previo. Bandas parenquimatosas densas en lóbulo medio y língula. Enfisema centrolobulillar y paraseptal. Engrosamiento septal irregular basal derecho. Masa mediastínica mal definida asociada a conglomerado de adenopatías hiliares y subcarinales que alcanzan los 78 mm de diámetro máximo en su conjunto, mayor que en el estudio previo que oblitera esofágo medio y distal. Quiste renal izquierdo de 18 mm. Corazón de tamaño normal. Grandes vasos mediastínicos de trayecto y calibre normales. Ateromatosis aórtica. Hernia de Bochdalek bilateral. Lesiones redondas e hipodensas hepáticas de hasta 4 mm. El esófago presenta leve dilatación proximal al tercio medio y a nivel de la carina presenta una imagen polipoidea de 8 mm. Esqueleto torácico sin lesiones traumáticas ni infiltrativas evidentes. Se ha agregado leve derrame pleural derecho.
Impresión diagnóstica: Masa pulmonar derecha de aspecto neoplásico asociado a engrosamiento septal que podría corresponder a linfangitis carcinomatosa, y a masa- conglomerado de adenopatías hiliares y subcarinales de mayor tamaño que en estudio previo, que obliteran el esófago a ese nivel. Nódulo espiculado en LSD. Enfisema pulmonar. Atelectasia casi completa del lóbulo medio. Leve derrame pleural derecho.